Informe de TC de tórax

Hallazgos:
Arbol traqueo bronquial principal permeable. Atelectasias subsegmentarias en lóbulo medio, língula y segmento anterior del lóbulo superior izquierdo. No se observan focos de condensación. Persisten sin cambios los nódulos pulmonares sólidos, el mayor de ellos en el segmento apico posterior del lóbulo superior izquierdo, mide 5 mm. Los nódulos calcificados de hasta 7 mm bilaterales, tampoco presentan cambios. No se observan focos de condensación. Superficie pleural y pericardio sin alteraciones. Grandes vasos mediastínicos de calibre y trayecto conservado. Algunas placas de ateromas calcificadas en arco aórtico, arterias coronarias y vasos supra-aórticos. Corazón de tamaño conservado. Se observan algunas calcificaciones en el plano valvular mitral, sin cambios. Linfonodos mediastíncos de tamaño conservado, algunos calcificados. Pequeña hernia hiatal por deslizamiento. Cambios degenerativos de columna dorsal. Algunas lesiones de líticas de aspecto de hemangiomas de cuerpos vertebrales. No se observan lesiones de aspecto agresivo.

Impresión diagnóstica:
Control de nódulos pulmonares de naturaleza indeterminada, estables en tamaño. Ateromatosis cálcica aórtica, de vasos supraaórticos y coronaria. Pequeña hernia hiatal.